Hallazgos:
Tubo traqueal con el extremo distal a 1 cm. de la carina. La adquisición focalizada en expiración, por lo que los bronquios principales aparecen casi colapsados. Escasa Insuflación del parénquima pulmonar, reconociéndose opacidades parenquimatosas en los segmentos anteriores de ambos lóbulos superiores con patrón de vidrio esmerilado asociado a retículo intralobulillar, atelectasia pasiva de ambos lóbulos inferiores y el aspecto más posterior de ambos lóbulos superiores. Derrame pleural bilateral moderado a severo cuya densidad es cercana a la del agua, alcanza un espesor de 4.5 cm. a derecha y 2.5 cm. a izquierda. No se demuestra neumotórax. Marcapaso con extremo distal de electrodo a nivel del ventrículo derecho. Aorta torácica de calibre normal. Arteria pulmonar de calibre conservado. Corazón de tamaño normal. Leve engrosamiento posiblemente postquirúrgico del plano pericárdico. Los cortes que incluyen abdomen muestran ascitis perihepática.

Impresión:
Importante derrame pleural bilateral que determina atelectasia pasiva de lóbulos inferiores. Opacidades pulmonares parenquimatosas bilaterales concordantes con el diagnóstico de distres respiratorio.